Tomografía computada de tórax

Hallazgos:
Arbol traqueo-bronquial principal permeable. Pulmones sin imágenes de condensación ni nódulos. Atelectasia parcial del lóbulo medio con leve dilatación bronquial cilíndrica proximal. Superficies pleurales y pericardio sin alteraciones. Corazón de tamaño normal. Grandes vasos mediastínicos de trayecto y calibre normales. Leve ateromatosis cálcica del arco aórtico. No se observan linfonodos mediastínicos aumentados de tamaño. Esqueleto torácico sin lesiones.

Impresión diagnóstica:
Atelectasia parcial cicatrizal del lóbulo medio.